Antecedentes clínicos: Neumonía de la base derecha, accidente cerebrovascular secuela no, hipertensión arterial, cáncer de próstata.
Hallazgos: Vía aérea principal permeable. Engrosamiento bronquial. Focos de relleno alveolar en los segmentos basales posteriores y laterales de los lóbulos inferiores, los de la base derecha de mayor tamaño y los de la base izquierda no presentes en cortes de tomografía de abdomen del día previo. Quiste pulmonar aislado de 12 mm peribroncovascular en el lóbulo superior derecho, inespecífico. Derrame pleural laminar bilateral. Grandes vasos mediastínicos de calibre conservado. Calcificaciones parietales aórticas y en el origen de troncos supraaórticos. Corazón aumentado de tamaño. No se observa derrame pericárdico. Calcificaciones coronarias. Linfonodos mediastínicos no mayores de 10 mm. Esqueleto torácico sin lesiones destructivas. Pequeños focos escleróticos costales derechos que pueden corresponder a focos de enostosis.
Impresión diagnóstica: Hallazgos compatibles con neumonía basal. Ateromatosis aortocoronaria.